Tomografía computada de tórax
Descripción de hallazgos: Árbol tráqueo-bronquial principal permeable. Grandes vasos mediastínicos de trayecto y calibre normal Ateromatosis aortica, con placa no calcificada de ateroma en tercio medio de la aorta descendente, de 9 mm. de espesor y superficie irregular. Pulmones bien insuflados. Tenue enfisema paraseptal y centrolobulillar en ambos lóbulos superiores. Nódulos pulmonares bilaterales, de bordes bien definidos, se ubican en los segmentos lateral del lóbulo medio, basal medial derecho y basal posterior izquierdo miden 14, 25 y 6 mm. respectivamente. No se observa derrame pleural. No se observa linfonodos mediastínicos aumentados de tamaño. Corazón de tamaño normal.
Impresión diagnóstica: Nódulos pulmonares bilaterales compatibles con implantes secundarios. Ateromatosis aortica, placa de alto riesgo en aorta descendente.